HALLAZGOS:
Árbol traqueo-bronquial principal permeable. Imágenes de impactación mucosa de la vía aérea distal. Secreciones en bronquio fuente izquierdo. Focos de condensación, que comprometen el lóbulo medio, predominantemente en su segmento lateral, el segmento basal lateral del LID, el segmento inferior de la língula y el segmento basal anteromedial del LII. Además existen algunas bandas atelectásicas subsementarias bibasales. Superficies pleurales y pericardio sin alteraciones. Corazón de tamaño normal. Grandes vasos mediastínicos de trayecto y calibre normales. El tronco de la arteria pulmonar mide 28 mm. Linfonodos mediastínicos de tamaño normal. Esqueleto torácico sin lesiones traumáticas ni infiltrativas evidentes. Calcificación puntiforme en el segmento visible del lumen vesicular, que puede corresponder a cálculo y puede ser mejor cateterizado con ultrasonido.

IMPRESIÓN DIAGNÓSTICA:
Neumonia multifocal.